Tomografía computada de tórax
Hallazgos: Árbol tráqueo-bronquial principal permeable. Grandes vasos mediastínicos de trayecto y calibre normal. Pulmones bien insuflados, no se observan imágenes de condensación. Banda atelectasica del LII. Innumerables nódulos pulmonares, de hasta 13 mm, de distribución al azar en el parénquima pulmonar. Mínimo derrame pleural derecho. No se observa linfonodos mediastínicos aumentados de tamaño. Corazón de tamaño normal. Numerosas lesiones focales hepáticas que podrían corresponder a implantes secundarios. Presencia de líquido libre intraabdominal. Cambios degenerativos de la columna vertebral dorsal.
Impresión: Múltiples lesiones focales pulmonares de origen metastásico.